Informe de TC de tórax

Hallazgos:
Árbol traqueo-bronquial principal permeable. No se observan focos de condensación. Pequeño nódulo de 3 mm en el segmento posterior del lóbulo superior derecho (imagen 133), sin cambios. No han aparecido otros nódulos. Superficies pleurales y pericardio sin alteraciones. No se observa linfonodos mediastínicos aumentados de tamaño. Grandes vasos mediastínicos de trayecto y calibre conservados. Corazón de tamaño normal. Esqueleto torácico sin lesiones traumáticas ni destructivas. Reservorio de quimioterapia en región pectoral derecha con catéter con extremo distal en vena cava superior.

Impresión diagnóstica:
Nódulo del LSD, estable.